TOMOGRAFÍA COMPUTADA DE TÓRAX
HALLAZGOS: Artefacto por movimiento cardíaco. Adecuado contraste de arteria pulmonar y ramas principales. No se observa defectos de llene sugerentes de trombos. Tronco arterial pulmonar de calibre normal. Corazón de tamaño normal. No se observa derrame pericárdico. Aorta torácica de calibre normal, permeable. Como variante anatómica, la arteria vertebral izquierda nace del arco aórtico. No se observa adenopatías mediastínicas. Derrame pleural bilateral leve, mayor a derecha. Vía aérea principal permeable. Atelectasias bibasales y en língula. No se observa focos de condensación ni nódulos sospechosos. Esqueleto sin lesiones destructivas.
IMPRESIÓN: Sin evidencias de tromboembolismo pulmonar. Derrame pleural bilateral.